Informe de TC de tórax
Hallazgos: Persiste el engrosamiento de la pared traqueal y la estenosis subglótica, sin cambios significativos. Resto del árbol bronquial principal de calibre normal, permeable. Extensa condensación que compromete la totalidad de lóbulo inferior derecho asociado a leve derrame pleural, con disminución de volumen de este lóbulo comprometido. Opacidades de relleno alveolar de predominio peribroncovascular en lóbulo medio, lingula y lóbulo inferior izquierdo. Adenopatías paratraqueales inferiores bilaterales y subcarinales de hasta 11mm. Grandes vasos mediastínicos de trayecto y calibre normal. Corazón de tamaño normal.
Impresión: Extensa condensación del lóbulo inferior derecho y opacidades de relleno alveolar de predominio peribroncovascular en lóbulo medio, língula y lóbulo inferior izquierdo, de probable etiología inflamatorio-infeccionsa. Leve derrame pleural derecho. Adenopatías mediastínicas. Estenosis subglótica sin cambios significativos.